Informe de TC de tórax
Hallazgos: Árbol traqueo-bronquial principal permeable. Pulmones sin imágenes de condensación. Pequeño nódulo pulmonar sólido de 3 mm en el segmento basal posterior del LID (imagen 185). Superficies pleurales y pericardio sin alteraciones. Corazón de tamaño normal. Grandes vasos mediastínicos de trayecto y calibre normales. No se observa linfonodos mediastínicos aumentados de tamaño. Esqueleto torácico sin lesiones traumáticas ni infiltrativas evidentes. Leve aumento de tamaño de la glándula tiroides.
Impresión: Pequeño nódulo pulmonar derecho, de naturaleza indeterminada. Bocio leve.